Tomografía computada de tórax

Hallazgos:
Enfermedad pulmonar difusa caracterizada por patrón de tipo reticular. Tronco de la arteria pulmonar aumentada de calibre (34 mm). Cámaras cardíacas de aspecto normal. Calcificaciones en el territorio de arterias coronarias. Dilatación del esófago. No se observa derrame pleural ni derrame pericárdico.

Impresión diagnóstica:
Enfermedad pulmonar difusa. Por sus características puede corresponder a una NSIP fibrosa o una UIP con patrón atípico. La asociación con dilatación del esófago hace plantear la posibilidad de colagenopatía asociada.